INFORME DE TC DE TÓRAX

HALLAZGOS:
Árbol tráqueo-bronquial principal permeable. Ateromatosis cálcica del arco aórtico y de la aorta descendente, con dilatación aneurismática del arco aórtico distal de hasta 35mm. Masa de partes blandas, de bordes suavemente lobulados y bien definidos, con un realce homogéneo, sin calcificaciones, que mide aproximadamente 46 x 33 x 74mm, ubicada en el mediastino anterior, inmediatamente anterior a la aorta ascendente, al tracto de salida del ventrículo derecho y al tronco de la arteria pulmonar. No se observa linfonodos mediastínicos aumentados de tamaño. Bandas atelectásicas a nivel del lóbulo superior derecho. Opacidades reticulares y en vidrio esmerilado de predominio en la periferia pulmonar y en los segmentos posteriores, lo que se asocia a leve enfisema en el lóbulo medio, en la língula y en los lóbulos inferiores, además de bronquiolectasia asilada en el lóbulo inferior derecho. No se observan nódulos pulmonares. No se observa derrame pleural. Corazón de tamaño normal. Fractura por acuñamiento del cuerpo vertebral de T8

IMPRESIÓN:
Signos de enfermedad pulmonar difusa con escasos elementos de fibrosis. Leve enfisema paraseptal. Masa mediastínica anterior compatible con timoma. Ateromatosis cálcica del arco aórtico y de la aorta descendente, con dilatación aneurismática del arco aórtico distal. Bandas atelectásicas a nivel del lóbulo superior derecho. Fractura por acuñamiento del cuerpo vertebral de T8 /addendum 27-Sep-13 Addendum creado por [NOMBRE] Addendum: Se revisa imagenes la imagen mediastinica impresionja corresponder a liquido pericardico posiblemente y no a timoma.